Informe de TC de tórax
Hallazgos: Árbol traqueo-bronquial principal permeable. Secuelas actínicas, sin cambios significativos. Opacidad nodular pulmonar pericisural, de forma triangular leve retracción del parénquima adyacente, en el segmento posterior del lóbulo superior derecho, tamaño (Imagen 112). Otra opacidad nodular en el segmento posterior del lóbulo superior derecho (imagen 125), que determina tracción de la cisura adyacente, impresiona de leve menor tamaño respecto estudio previo. Aparición de un nódulo pulmonar sólido de 5 mm en el segmento basal medial del lóbulo inferior derecho (imagen 238). Áreas parcheadas de vidrio esmerilado en lóbulos inferiores, de predominio izquierdo, asociadas a pequeños nódulos peribroncovasculares, a izquierda han disminuido. No se observa derrame pleural ni pericárdico. Corazón de tamaño normal. Leve menor calibre de la vena yugular interna derecha, compatible con trombosis crónica. Restantes vasos mediastínicos de trayecto calibre normales. Ateromatosis calcificada aortocoronaria Discreto aumento de tamaño de linfonodo prevascular, actualmente mide 6 mm, en su diámetro menor. Esqueleto torácico sin lesiones traumáticas ni infiltrativas.
Impresión: Aparición de nódulo pulmonar en el lóbulo inferior derecho, de naturaleza indeterminada. Leve disminución de las opacidades en vidrio esmerilado del lóbulo inferior izquierdo. Resto del examen sin nuevos hallazgos relevantes que consignar.